Hallazgos: Árbol traqueo-bronquial principal permeable. Signos de lobectomía inferior izquierda. Opacidades reticulares de aspecto cicatricial en língula. Pulmones sin imágenes de condensación. Nódulo sólido de 4 mm (Imagen 57) paracisural derecho, sin cambios. Nódulo en vidrio esmerilado en segmento ápico-posterior del lóbulo superior izquierdo de 6 mm (Imagen 39), sin cambios. Nódulo sólido en el segmento superior del lóbulo inferior izquierdo de 6 mm (Imagen 54), sin cambios Nódulo en vidrio esmerilado de 4 mm en el segmento basal posterior del lóbulo inferior izquierdo (imagen 62), sin cambios. No han aparecido nuevos nódulos. Superficies pleurales y pericardio sin alteraciones. Corazón de tamaño normal. Grandes vasos mediastínicos de calibre y trayecto normales. No se observan linfonodos mediastínicos aumentados de tamaño. Esqueleto torácico sin lesiones traumáticas ni destructivas. Cambios degenerativos en columna dorsal. Hernia diafragmática posterior derecha con contenido adiposo. Disminución difusa de la densidad hepática compatible con esteatosis.
Impresión: Nódulos pulmonares bilaterales de naturaleza indeterminada, estables en tamaño.